INFORME DE TC DE TÓRAX
DESCRIPCIÓN DE HALLAZGOS: Vía aérea principal permeable. No se observa focos de condensación ni nódulos pulmonares, tampoco derrame pleural. Grandes vasos mediastínicos permeables y de calibre conservado. Corazón de tamaño normal, no se observa derrame pericárdico. Linfonodos normales. Pequeña hernia diafragmática posterior derecha, con contenido adiposo, sin signos de complicación. Sin lesiones óseas de carácter agresivo.
IMPRESIÓN DIAGNÓSTICA: Sin evidencia de diseminación secundaria.